TOMOGRAFÍA COMPUTADA DE TÓRAX

HALLAZGOS:
El nódulo del lóbulo superior derecho y lóbulo inferior derecho, ambos menores de 4 mm de diámetro, no presentan variaciones con respecto a tomografía previa. Nódulo calcificado menor de 2 mm de diámetro en el segmento basal lateral del lóbulo inferior izquierdo, sin variaciones. No han aparecido nuevos nódulos pulmonares. No se observa derrame pleural. El árbol traqueobronquial principal permeable. No se observa linfonodos mediastínicos aumentados de tamaño. Placas calcificadas en aorta y arterias coronarias. Cámaras cardíacas de tamaño normal.

IMPRESIÓN DIAGNÓSTICA:
Pequeños nódulos de naturaleza indeterminada, estables en tamaño. Nódulo calcificado de aspecto benigno del lóbulo inferior izquierdo.